TOMOGRAFÍA COMPUTADA DE TÓRAX

HALLAZGOS:
Vía aérea principal. Condensación atelectásica del lóbulo inferior izquierdo, de menor cuantía que en examen previo. Opacidad nodular de 7 mm en segmento superior del lóbulo inferior derecho. No se observa derrame pleural. Significativa disminución de tamaño de masa sólida cervical-supraclavicular izquierda, actualmente mide aproximadamente 4 x 4 cm (previo 7 cm de eje mayor), englobando las arterias subclavia y vertebral ipsilaterales, las que se encuentran permeables. Masa sólida subcarinal y retrotraqueal, con extensión a la región paraespinal y pared torácica posterior derechas, que han disminuido significativamente de tamaño. Alteración de la estructura ósea de arcos costales posteriores derechos y vértebras adyacentes a la masa, ya visible en examen previo. Grandes vasos mediastínicos de trayecto y calibre normales. Corazón de tamaño normal. Linfonodo del ligamento pulmonar derecho de 12 mm. Pequeña hernia diafragmática posterior derecha, con contenido adiposo. Compromiso lítico-esclerótico de vértebra T9.

IMPRESIÓN DIAGNÓSTICA:
Disminución significativa de tamaño de la masa sólida cervical-supraclavicular izquierda, masa mediastínica posterior y la adenopatías visibles en examen previo. Pequeño nódulo pulmonar derecho de naturaleza indeterminada. Imágenes líticas-escleróticas óseas sin variaciones.